Hallazgos: No se observa nódulos pulmonares. Árbol traqueo bronquial principal permeable. Las estructuras vasculares mediastínicas no presentan alteraciones. No se observa linfonodos mediastínicos aumentados de tamaño. Cámaras cardíacas de tamaño normal.
Impresión diagnóstica: Sin evidencias de diseminación intratorácica de su enfermedad de base.